TOMOGRAFÍA COMPUTADA DE TÓRAX

HALLAZGOS:
Leve neumotórax derecho. Tubo pleural que ingresa por el 6º espacio intercostal derecho con extremo distal en segmento posterior de lóbulo superior derecho. Moderado enfisema centrolobulillar heterogéneo, de predominio en lóbulos superiores. Banda atelectásica en segmentos basales del lóbulo inferior derecho. Árbol traqueo-bronquial principal permeable. No se observa derrame pleural. No se observa derrame pericárdico. Corazón de tamaño normal. Grandes vasos mediastínicos de trayecto y calibre normales. No se observan linfonodos mediastínicos aumentados de tamaño. Esqueleto torácico sin lesiones traumáticas ni destructivas.

IMPRESIÓN:
Mínimo neumotórax derecho. Presencia de bullas subpleurales en vértice derecho y moderado enfisema pulmonar. Atelectasia basal derecha.